TC de tórax
Hallazgos: Árbol tráqueo-bronquial principal permeable. Pulmones bien insuflados, sin imágenes de condensación. Líneas atelectásicas en segmento basal antero medial de LII. Foco de atenuación en vidrio esmerilado en segmento superior del LII Nódulo sólido periférico de 4 mm en el segmento apicoposterior de LSI. No se observa derrame pleural. Grandes vasos mediastínicos de trayecto y calibre normal. Tronco de arteria pulmonar de 27 mm. Ateromatosis cálcica de la aorta Corazón de tamaño normal. Hipertrofia de las paredes del VI No se observa linfonodos mediastínicos aumentados de tamaño.
Impresión diagnóstica: Foco de atenuación en vidrio esmerilado en el lóbulo inferior izquierdo, posiblemente de naturaleza inflamatoria. Pequeño nódulo pulmonar, de naturaleza indeterminada. Ateromatosis cálcica de la aorta.